Informe de TC de tórax

Descripción de hallazgos:
En el mediastino visceral superior se identifica una masa solidoquística, tabicada, de bordes bien definidos, que mide 53 x 42 mm. El componente sólido presenta una calcificación gruesa excéntrica, se continúa hacia cefálico con el lóbulo tiroídeo izquierdo y presenta similar captación de contraste que el parénquima tiroideo. No se observa invasión de estructuras adyacentes. Desplaza hacia anterior al esófago y la tráquea, comprimiendola levemente. La tiroides presenta otros nódulos hipodensos, bien definidos, menores de 1 cm. Nódulo sólido en lóbulo inferior derecho de 5 mm (imagen 186). Quiste con contenido aéreo en el segmento apical del lóbulo superior derecho, con componente nodular de 5 mm en vidrio esmerilado en su borde superior. Bandas atelectásicas basales izquierdas y en lóbulo medio. No se observan linfonodos mediastínicos mayores a 10 mm. Corazón de tamaño normal. Sin derrame pericárdico. Tronco de la arteria pulmonar de calibre normal, mide 27 mm. Aorta de calibre y trayecto normal. Ateromatosis con placas calcificadas en aorta. Esqueleto torácico sin lesiones óseas destructivas. Discopatía degenerativa de columna vertebral.

Impresión:
Bocio multinodular con gran extensión intratorácica dependiente del lóbulo tiroideo izquierdo, la que comprime el esófago y parcialmente la tráquea . Nódulo pulmonar en lóbulo inferior derecho, indeterminado. Quiste de contenido aéreo con componente nodular en vidrio esmerilado en el LSD. Se sugiere controlar.